TC de tórax

Hallazgos:
Disminución de calibre de la aorta torácica descendente a nivel del istmo, donde alcanza un diámetro mínimo de 6 x 9 mm. Los restantes segmentos de la aorta torácica son de calibre y trayecto conservados. Aumento del calibre de arterias subclavias, mayor a derecha, donde presenta un diámetro de 16 mm. El origen de arteria subclavia izquierda es proximal al sitio de coartación. Desarrollo de circulación colateral de arterias intercostales superiores, inmediatamente distal al sitio de coartación y de ramas de arterias subclavias. Arterias mamarias de calibre normal, simétricas. Válvula aórtica tricúspide. Las medidas de la aorta son: Segmento Medida (mm) Anillo valvular aórtico 23 x 19 Porción sinusal 26 x 27 x 27 Unión sino-tubular 26 x 26 Aorta ascendente proximal 28 x 30 Arco aórtico distal 26 x 27 Aorta descendente proximal a estenosis 16 x 16 Aorta en sitio de coartación 3 mm Aorta torácica descendente distal a estenosis 23 x 23 mm Aorta torácica supradiafragmática 17 x 17 mm Tronco de la arteria pulmonar de 24 mm de diámetro. Corazón de tamaño normal. En tres cámaras el grosor de la pared del VI en diástole alcanza 9 mm. No se observa adenopatías mediastínicas. Pericardio sin alteraciones. No se observa derrame pleural. Árbol traqueo-bronquial principal permeable. Engrosamiento de las paredes bronquiales. Pulmones adecuadamente insuflados, sin imágenes de condensación ni nódulos sospechosos. Esqueleto torácico sin lesiones destructivas ni infiltrativas.

Impresión:
Coartación aórtica severa, con desarrollo de circulación colateral intercostal y de ramas subclavias.